Tomografía computada de tórax
Hallazgos: Árbol tráqueo-bronquial principal permeable. Grandes vasos mediastínicos de trayecto y calibre normal. Pulmones bien insuflados, sin sombras de condensación. Se observa un nódulo de 4mm en segmento superior del lobulo inferior derecho y un nódulo de 6 mm en segmento anterior del lobulo superior izquierdo. En lóbulo medio, se observa una dilatación bronquial rellena de contenido mucoso. No se observa derrame pleural. No se observa linfonodos mediastínicos aumentados de tamaño. Corazón de tamaño normal. No se observan alteraciones del esqueleto torácico.
Impresión diagnóstica: Pequeños nódulos pulmonares de naturaleza indeterminada. Broncocele del lobulo medio.